Tomografía computada de tórax

Hallazgos:
Examen técnicamente adecuado, con buena opacificación de la arteria pulmonar y sus ramas. No se observa defectos de llene en el árbol arterial pulmonar compatibles con trombos. Tronco de la arteria pulmonar de 31 mm de diámetro. Cámaras cardiacas de tamaño conservado, con relación VD/VI < 1. Grandes vasos mediastínicos de trayecto y calibre conservado. Ateromatosis calcificada aórtica. No se observa linfonodos mediastínicos aumentados de tamaño. No se identifica derrame pleural ni pericárdico. Tráquea y bronquios principales permeables. No se identifica imágenes de condensación. Los nódulos sólidos descritos en estudio previo no muestran cambios significativos de tamaño o morfología. No han aparecido otros nódulos. Esqueleto torácico sin lesiones de aspecto agresivo. Hernia hiatal.

Impresión:
Examen sin evidencia de tromboembolismo pulmonar. Nódulos pulmonares bilaterales, sin cambios, que pudieran ser de origen neoplásico. Hernia hiatal. Ateromatosis aórtica.